Tomografía computada de tórax

Descripción de hallazgos:
Árbol tráqueo-bronquial principal permeable. Bronquiectasia aislada en el LSI. Grandes vasos mediastínicos de trayecto y calibre normal. Campos pulmonares sin imágenes de condensación. Tenue patrón reticular bilateral, su pleural, mayor la regiones medias. Pequeños nódulos de 3 mm o menos. Nódulos completamente calcificados en el lóbulo medio y en LII. Superficies pleurales y pericardio sin alteraciones. No se observa derrame pleural. No se observa linfonodos mediastínicos aumentados de tamaño. Corazón de tamaño normal. Esqueleto torácico sin evidencias de lesiones traumáticas o destructivas. Nódulo tiroideo hiperdenso derecho de 17 mm, heterogéneo, de contornos bien delimitados.

Impresión diagnóstica:
Nódulo tiroideo derecho según lo descrito. Tenues patrón reticular bilateral que puede corresponder a una enfermedad intersticial inicial.